TC de tórax
Hallazgos: Árbol traqueo-bronquial principal permeable. No se observa focos de condensación. Nódulo de 3 mm en segmento apicoposterior de lóbulo superior izquierdo (imagen 150). No se observa otros nódulos mayores a 4 mm. No se observa derrame pleural ni pericárdico. Corazón de tamaño normal. Grandes vasos mediastínicos de calibre y trayecto normales. Aorta con algunas calcificaciones parietales. Linfonodos hiliares bilaterales calcificados. Espondilosis dorsal multisegmentaria. No se observa lesiones óseas traumáticas ni infiltrativas. Defecto de pared abdominal en flanco derecho de 30 mm con protrusión de contenido adiposo cubierto por músculo dorsal ancho.
Impresión: Pequeño nódulo pulmonar izquierdo, inespecífico. Hernia parietal abdominal del flanco derecho con contenido adiposo.